TC de tórax

Descripción de hallazgos:
Contraste adecuado de la arteria pulmonar y sus ramas, no se observaron defectos de llenado que sugieran trombos. Tronco arterial pulmonar de calibre normal. Corazón de tamaño normal, sin derrame pericárdico. Aorta permeable y de calibre normal. No ha aparecido derrame pleural ni neumotórax. Algunos linfonodos hiliares derechos de hasta 11 mm. Vía aérea principal permeable. Focos de vidrio esmerilado y de condensación parcheados tanto peribroncovasculares como periféricos en todos los lóbulos. No se observaron lesiones óseas de carácter agresivo. Ascenso de la cúpula frénica izquierda. Sin lesiones óseas de carácter agresivo. Hígado con bordes nodulares, hipertrofia del lóbulo caudado y disminución de tamaño del lóbulo izquierdo. Esplenomegalia. Circulación colateral en hilio esplénico. Pequeña calcificación en el lóbulo tiroideo izquierdo.

Impresión:
Hallazgos compatibles con neumonía multifocal, patrón altamente sugerente de Covid 19. Sin evidencias de tromboembolismo pulmonar. Pequeñas adenopatías hiliares derechas. Signos de daño hepático crónico asociado a hipertensión portal.